Tomografía computada de tórax
Hallazgos: Se logra adecuado contraste a nivel de arteria pulmonar y ramas segmentarias. Grandes defectos de llene compatibles con trombos en arterias pulmonares derecha e izquierda con extensión a ramas segmentarias y subsegmentarias de ambos de lóbulos superiores, inferiores y lóbulo medio. Dilatación de la arteria pulmonar a nivel de la bifurcación, mide 31 mm. Dilatación de aurícula y ventrículo derechos, con desviación del septo y relación VD/VI mayor a 1. Árbol tráqueo-bronquial principal permeable. Pulmones bien insuflados, banda atelectásica subsegmentaria basal izquierda. Grandes vasos mediastínicos de trayecto y calibre normal. No se observa derrame pleural. No se observa linfonodos mediastínicos aumentados de tamaño.
Impresión: Tromboembolismo pulmonar bilateral bilateral, con signos de sobrecarga del ventrículo derecho.